Hallazgos: Tráquea y bronquios principales permeables. Impactaciones mucosas en la vía aérea distal de lóbulos superiores. No se observan focos de condensación. Persisten los nódulos centrolobulillares mal definidos pequeños en vidrio esmerilado en lóbulos superiores, mayores a derecha, sin cambios. Enfisema paraseptal sustancial con bulas de hasta 23 mm y enfisema centrolobulillar leve, sin cambios. Nódulo sólido poligonal del segmento basal lateral izquierdo de 6 mm, con pequeña prolongación pleural, con aspecto de linfonodo intrapulmonar. No se identifica derrame pleural ni pericárdico Corazón de tamaño normal. Grandes vasos mediastínicos permeables y de calibre conservado. Ateromatosis aórtica no calcificadas. Arteria subclavia derecha aberrante, como variante anatómica. No se observan linfonodos mediastínicos, hiliares ni axilares aumentados de tamaño. No se observan lesiones óseas traumáticas ni destructivas. Pequeños nódulos tiroideos hipodensos bilaterales.
Impresión diagnóstica: Enfisema pulmonar y nodulillos centrolobulillares en vidrio esmerilado en lóbulos superiores, que pueden corresponder a bronquiolitis respiratoria relacionada con hábito tabáquico. Ateromatosis aórtica. Muy pequeños nódulos tiroideos.